Informe de TC de tórax

Hallazgos:
Árbol traqueo-bronquial principal permeable. Múltiples nódulos pulmonares sólidos bilaterales, de distribución aleatoria, la mayoría de los cuales han aumentado discretamente de tamaño. Por ejemplo, en el segmento basal posterior del lóbulo inferior derecho un nódulo que previamente medía 4 mm y actualmente mide 6 mm (imagen 155); otro nódulo del segmento basal posterior del lóbulo inferior izquierdo previamente medía 3 mm y actualmente mide 5 mm (imagen 240). También se han hecho evidentes pequeños nódulos pulmonares que antes eran puntiformes y actualmente miden cerca de 3 mm, por ejemplo en segmento anterior de lóbulo superior derecho (imágenes 79, 92, 106,), en segmento superior del lóbulo inferior derecho ( imágenes 80, 88, 102), en segmento superior del lóbulo inferior izquierdo (imagen 98), etc.. Compromiso pulmonar intersticial caracterizado por tenue retículo periférico y atenuación en vidrio esmerilado, sin cambios. No se observa panalización y bronquiectasias. No se aprecia derrame pleural ni pericárdico. Corazón de tamaño normal. Persisten sin cambios las placas ateromatosas calcificadas, algunas de ellas de aspecto vulnerable en el cayado aórtico. Tronco de la arteria pulmonar de 30 mm. No se observan linfonodos mediastínicos aumentados de tamaño. Esqueleto torácico sin lesiones traumáticas ni destructivas evidentes.

Impresión diagnóstica:
Leve aumento de tamaño de los nódulos pulmonares visibles en el examen previo, que dado su evolución impresionan de origen metastásico. Signos de enfermedad pulmonar difusa inicial, sin cambios. Placas de ateroma de aspecto vulnerable en el cayado aórtico.